TC de tórax
Descripción de hallazgos: El territorio vascular pulmonar se observa parcialmente opacificado. En estas condiciones no se visualizan evidentes signos de tromboembolismo pulmonar. La arteria pulmonar principal es de calibre normal y no se observan signos de sobrecarga ventricular derecha. Engrosamiento de paredes bronquiales e irregularidad de éstas, de aspecto inflamatorio. Enfisema centrolobulillar y paraseptal, mayor en las regiones superiores de ambos pulmones. Opacidades parenquimatosas posteriores bilaterales compatibles con atelectasia subsegmentaria. No se observa derrame pleural. Aorta de calibre y trayecto conservado. Linfonodos mediastínicos de tamaño y estructura normal.
Impresión: Bandas atelectásicas basales posteriores bilaterales, inespecíficas. Enfisema pulmonar.